Tomografía computada de tórax
Hallazgos: Aumento del derrame pleural al comparar con estudio previo, loculado. Persiste condensación y atelectasia pasiva del lóbulo inferior izquierdo y la língula. La condensación de aspecto nodular de 3 cm del lóbulo inferior izquierdo permanece sin variaciones. Difuso engrosamiento de septos interlobulillares en el lóbulo superior izquierdo. En el pulmón derecho se observan varios nódulos, menores de 5 mm. La aorta ascendente mide 30 mm y la descendente 22 mm. El tronco de la arteria pulmonar principal mide 26 mm. Corazón de tamaño normal. En el mediastino se observan linfonodos aumentados de tamaño en la ventana aorto pulmonar de hasta 10 mm de diámetro. Adenopatías axilares a izquierdas, la de mayor tamaño de 13 mm.
Impresión diagnóstica: Aumento del derrame pleural izquierdo loculado. Lesión sospechosa de una masa pulmonar neoplásica en el lóbulo inferior izquierdo. Engrosamiento septal izquierdo con aspecto de linfangitis carcinomatosa. Pequeños nódulos pulmonares derechos de naturaleza indeterminada que pueden corresponder a implantes secundarios. Adenopatías mediastínicas. Adenopatías axilares izquierdas.